Informe de TC de tórax

Hallazgos:
Se obtuvo adecuada representación del territorio arterial pulmonar con la inyección de contraste endovenoso. No observo defectos de llene que sugieran la presencia de trombos. El tronco de la arteria pulmonar mide 3 cm. Corazón de tamaño normal con aumento de diámetro en el ventrículo derecho. Calcificación del anillo valvular mitral. Reflujo de medio contraste a las venas hepáticas. Derrame pleural bilateral de leve cuantía. Calcificación del arco aórtico y aorta descendente. Tráquea y bronquios principales permeables, leve enfisema en lóbulos superiores. No observo opacidades pulmonares sugerentes de infarto. Signos de daño hepático crónico en cortes abdominales altos.

Impresión diagnóstica:
Sin evidencias de tromboembolismo pulmonar actual. Signos de hipertensión pulmonar y sobrecarga del ventrículo derecho. Ateromatosis aórtica. Derrame pleural leve. Signos de daño hepático crónico.